ANTECEDENTES CLINICOS: Obs. Fibrosis pulmonar. Tráquea y bronquios principales permeables y de calibre conservado. En el lóbulo superior izquierdo se observan algunas pequeñas opacidades lineales de aspecto residual. En ambos pulmonares, de predominio a derecha se visualiza un compromiso de aspecto intersticial caracterizado por opacidades lineales de predominio subpleural, asociado a bronquiectasias, bronquioloectasias por tracción y pequeñas imágenes quísticas subpleurales correspondiente a panalización. Las alteraciones visibles predominan en las regiones inferiores. En el lóbulo medio la bronquiectasias visibles son más prominentes, la que puede corresponder a bronquiectasias concomitantes al proceso intersticial descrito. No se observan nódulos definidos. Superficies pleurales normales. Grandes vasos de calibre y configuración normal. Ateromatosis aórtica. Corazón de tamaño normal. Linfonodos mediastínicos calcificados. No se observan linfonodos mayores de 10 mm de diámetro. Glándulas suprarrenales normales.

Impresión diagnóstica:
Hallazgos compatibles con fibrosis pulmonar de distribución y características compatibles con UIP. Bronquiectasias en el lóbulo medio. Ateromatosis aórtica.